Antecedentes: Obs sinusitis. Neumonía.
Descripción de hallazgos: Tráquea y bronquios permeables. Engrosamiento bronquial bilateral mayor en el lóbulo superior derecho. En el segmento apical del lóbulo superior derecho se observa una extensa imagen de ocupación del espacio aéreo, de contorno nodular, excavada, de 5 x 5 x 4,4 cm, que contacta ampliamente con la pared torácica de la región superior, y se asocia engrosamiento de septos interlobulillares adyacentes. La región excavada mide 18 mm y su pared es gruesa, de más de 10 mm en la zona de menor grosor. Adyacente a la lesión se observa un pequeño nódulo de 6 mm. En el resto del parénquima destaca una enfisema de predominio centrolobulillar, mayor en los lóbulos superiores. Superficies pleurales normales, sin derrame. Placas de ateroma en la pared aórtica. Aumento de calibre de la arteria pulmonar, mide 42 mm. Corazón de tamaño normal. Adenopatías mediastínicas paratraqueales derechas de hasta 12 mm y linfonodo paraaórtico izquierdo prominente, menor de 10 mm. No se observan adenopatías supraclaviculares y/o axilares. Leve engrosamiento de la glándula suprarrenal izquierda. Quistes hepáticos. No se observan lesiones óseas destructivas.
Impresión diagnóstica: Gran lesión excavada en el lóbulo superior derecho, que si bien pudiese corresponder a una lesión de origen infeccioso, es imprescindible descartar una enfermedad neoplásica. Enfisema pulmonar. Adenopatías mediastínicas. Importante dilatación de la arteria pulmonar.